TC de tórax
Antecedente clínico: Neumonia Intersticial Usuall. Variado. Traquea y bronquios permeables, de calibre conservado. Persiste signos de una enfermedad pulmonar intersticial con elementos de fibrosis, sin cambios significativos al comparar con estudio anterior de Septiembre de 2014. No se ven focos de condensación o nódulos. En el LII se observan dos focos de aumento de atenuación en vidrio esmerilado, que no eran evidentes en estudio anterior, una en segmento basal lateral y otro en segmento basal posterior. Superficies pleurales normales, sin derrame. Grandes vasos del mediastino y corazón sin cambios. No se observan linfonodos hiliares o mediastínicos aumentado de tamaño.
Impresión diagnóstica: Enfermedad pulmonar intersticial fibrosa sin cambios significativos al comparar con estudio anterior. Foco de aumento atenuación en vidrio del lado del LII, inespecíficos. Se sugiere controlar.